TC de tórax
Descripción de hallazgos: Árbol traqueo-bronquial principal permeable. Derrame pleural bilateral de leve cuantía y baja densidad, algo mayor a izquierda, asociada a atelectasia pasiva de los segmentos posteriores de ambas bases pulmonares Atelectasia subsegmentarias de los segmentos basales lateral y anterior del LID. Parénquima pulmonar sin imágenes de condensación ni nódulos mayores de 3 mm. Corazón de tamaño normal. Derrame pericardico de leve a moderada cuantía, con un espesor máximo hacia anterior de 11 mm. Grandes vasos mediastínicos de trayecto y calibre normales. No se observan linfonodos mediastínicos aumentados de tamaño. Cambios postquirúrgicos de esternotomía, con alambres de sutura esternales continuos. Resto del esqueleto tóracico sin lesiones destructivas.
Impresión diagnóstica: Leve derrame pleural bilateral de leve cuantía. Derrame pericardico de leve a moderada cuantía. Atelectasias bilaterales subsegmentarias. Cambios postquirúrgicos de esternotomía